Tomografía computada de tórax

Hallazgos:
Árbol traqueobronquial principal permeable. En el segmento superior del lóbulo inferior izquierdo se observa un nódulo calcificado de 4 mm (imagen 119), y una banda parenquimatosa de aspecto cicatricial. No se observan imágenes de enfermedad pulmonar intersticial. Algunas bandas atelectásicas en el lóbulo medio y ambos lóbulos inferiores. Superficies pleurales y pericardio sin alteraciones. Corazón de tamaño normal. Grandes vasos mediastínicos de trayecto conservados. Aorta ascendente dilatada a 40 mm, aorta descendente elongada, con calcificaciones parietales en el cayado y segmento descendente, porción proximal de arteria innominada y arteria subclavia izquierda. Calcificación coronaria moderada. En el espacio subcarinal observa un linfonodo aumentado de tamaño de hasta 14 mm, con calcificaciones. Pequeño nódulo de Schmorl en el márgen inferior del cuerpo vertebral T10, asociado a espondilosis dorsal.

Impresión:
Cicatriz parenquimatosa en el segmento superior del lóbulo inferior izquierdo. Dilatación de aorta ascendente, ateromatosis cálcica aórtica y coronaria. Adenopatía subcarinal parcialmente calcificada, posiblemente residual.